Tomografía computada de tórax
Hallazgos: Árbol tráqueo-bronquial principal permeable. Extensas opacidades parenquimatosas y disminución de volumen, de aspecto atelectásico de ambos lóbulos inferiores. Pequeño nódulo pulmonar sólido de 2-3 mm. de bordes bien delimitados y contornos lisos en el lóbulo medio (imagen 169), sin cambio. Derrame pleural bilateral leve, mayor a izquierda. Corazón de tamaño normal. Pericardio fino. A nivel de la vena yugular interna derecha, se identifica una imagen hipodensa endoluminal oclusiva, con flujo proximal y distal. Resto de grandes vasos mediastínicos de trayecto y calibre conservados. Tortuosidad de la arteria aórtica descendente. Tenues placas de ateroma calcificadas a nivel del arco aórtico. No se observa linfonodos mediastínicos aumentados de tamaño en su eje corto. Algunos linfonodos calcificados. Secuelas de fractura de tercer y cuarto arco costal posterior derecho. No se observa lesiones óseas infiltrativas. Se identifican dos sondas enterales, uno con extremo distal avanzada hacia estomago y otra con extremo distal no visible. Catéter venoso central subclavio derecho con extremo distal en vena cava superior.
Impresión: Trombosis venosa profunda oclusiva segmentaria de la vena yugular interna derecha. Pequeño nódulo pulmonar sólido derecho de aspecto indeterminado. Derrame pleural bilateral mayor a izquierda. Atelectasias parciales de ambos lóbulos inferiores.